Hallazgos:
Arbol tráqueo bronquial permeable. Grandes vasos mediastínicos permeables, con aumento del calibre de la arteria pulmonar, la que mide actualmente 35 mm. En ambas bases pulmones se identifican imágenes de retículo intralobulillar, bronquiectasias-bronquiolectasias por tracción y panalización, sin cambios significativos respecto a examen previo. Opacidad periféricas de ambos lóbulos superiores asociado a bronquiolectasias por tracción. Linfonodos mediastínicos levemente aumentados de tamaño. No se identifica derrame pleural ni neumotórax. Dilatación esofágica sin cambios respecto a examen previo.

Impresión diagnóstica:
Enfermedad pulmonar difusa secundario a esclerodermia, sin cambios significativos respecto a examen de enero del 2012. Aumento de calibre del tronco de la arteria pulmonar. Dilatación esofágica.